TOMOGRAFÍA COMPUTADA DE TÓRAX
HALLAZGOS: Árbol traqueo-bronquial principal permeable. Pulmones adecuadamente insuflados, sin imágenes de condensación ni nódulos. Superficies pleurales y pericardio sin alteraciones. Corazón de tamaño normal. Grandes vasos mediastínicos de trayecto y calibre normales. No se observa linfonodos mediastínicos aumentados de tamaño. Pequeño linfonodo calcificado axilar izquierdo. Esqueleto torácico sin lesiones. Catéter venoso central con extremo distal insinuado en aurícula derecha. Enfisema y aumento de volumen y densidad de las partes blandas supraclaviculares derechas en relación a sitio de entrada del catéter. Aumento difuso de tamaño la glándula tiroides, con pequeños nódulos hipodensos bilaterales.
IMPRESIÓN: Bocio.